TC de tórax

Hallazgos:
Árbol traqueo bronquial principal permeable. Pulmones adecuadamente insuflados. No se observan imágenes de condensación ni nódulos mayores a 4 mm. Superficies pleurales y pericardio sin alteraciones. Corazón de tamaño normal., Grandes vasos mediastínicos de calibre y trayecto conservado. No se observa linfonodos mediastínicos aumentados de tamaño. Adenopatías axilares bilaterales, la mayor a derecha de 17 mm. Esqueleto torácico sin lesiones óseas infiltrativas evidentes.

Impresión:
Adenopatías axilares bilaterales.